INFORME DE TC DE TÓRAX

HALLAZGOS:
Atelectasia pulmonar izquierda, asociada a una masa de partes blandas que ocluye el bronquio principal izquierdo a más de 2 cm de la carina. No es posible identificar los límites de ésta en el tejido atelectásico. Desviación del mediastino hacia la izquierda y sobreexpansión compensatoria del pulmón derecho, el que presenta enfisema paraseptal de moderada cuantía, predominantemente en el lóbulo superior. Áreas segmentarias de engrosamiento septal subpleural en el pulmón derecho, de carácter inespecífico. Densidad parenquimatosa apical derecha de aspecto cicatricial. Vasos mediastínicos de calibre normal. Calcificaciones parietales aórticas. Adenopatías prevasculares, en la ventana aortopulmonar y paraesofágicas izquierdas de hasta 12 mm y en mediastino contralateral a nivel paratraqueal derecho, de 11 mm de diámetro menor. Moderado derrame pleural izquierdo. Incidentalmente, se observa un quiste renal derecho.

IMPRESIÓN:
Masa pulmonar central izquierda, con obstrucción del bronquio principal y atelectasia lobar izquierda. Moderado derrame pleural ipsilateral. Adenopatías mediastínicas ipsilaterales y contralaterales. Enfisema pulmonar.